Informe de TC de tórax
Hallazgos: Granulomas calcificados en el lóbulo superior derecho. No se observan focos de condensación ni signos de compromiso intersticial. Leve engrosamiento de paredes bronquiales en las regiones centrales de ambos pulmones. Superficies pleurales sin alteración. Grandes vasos de configuración y calibre normal. Corazón de tamaño conservado. Linfonodos hiliares y mediastínicos normales.
Impresión: Tomografía axial computada de tórax sin hallazgos significativos.